Tomografía computada de tórax
Hallazgos: Se obtiene adecuada opacificación de la arteria pulmonar hasta sus ramas segmentarias, no identificando defectos de llene categóricos sugerentes de tromboembolismo pulmonar. Corazón de tamaño normal, con relación VD / VI menor de 1. Tronco de la arteria pulmonar de calibre normal, mide 28 mm. Vía aérea central principal permeable. Aumento significativo en densidad y extensión de las imágenes de condensación y en menor cuantía del vidrio esmerilado, con mayor compromiso hacia el aspecto posterior de ambos campos pulmonares. Hacia los lóbulos inferiores se observa predominio peribronquial de los focos de condensación, con algunas áreas de respeto subpleural que se han hecho más evidentes. No se han agregado derrame pleural ni pericárdico. Resto del estudio sin nuevos hallazgos.
Impresión: Estudio sin evidencia tromboembolismo pulmonar categórico. Progresión en densidad y extensión de las opacidades pulmonares multifocales, predominando actualmente las imágenes de condensación.